Informe de TC de tórax
Hallazgos: Vía aérea principal permeable. No se observa focos de condensación. Atelectasias subsegmentarias en língula y lóbulos inferiores. No se observa derrame pleural. Tronco de la arteria pulmonar aumentado de calibre hasta 42 mm. Aorta ascendente aumentada de calibre hasta 40 mm. Placas de ateroma calcificadas parietales aórticas, distribuidas en el arco y en aorta descendente. Corazón aumentado de tamaño, con crecimiento de las aurículas. Calcificaciones en los planos valvulares mitral y aórticos. Finas calcificaciones en arterias coronarias. Linfonodos mediastínicos de tamaño normal. Tiroides heterogénea, con imágenes nodulares hipodensas y calcificaciones. Pequeña hernia hiatal por deslizamiento.
Impresión diagnóstica: Aumento de calibre del tronco de la arteria pulmonar, sugerente de hipertensión pulmonar. Dilatación de aorta ascendente. Cardiomegalia con crecimiento de las aurículas. Signos de valvulopatía mitro aórtica. Ateromatosis cálcica aórtica y de arterias coronarias.